TC de tórax

Descripción de hallazgos:
Tráquea y bronquios principales permeables, de calibre normal. Pequeñas calcificaciones pleurales retractiles apicales de aspecto residual. Atelectasia subsegmentaria bilaterales. Nódulo sólido de base pleural de 6 mm en lóbulo inferior izquierdo (imagen 289) con características de posible linfonodo. Nódulos sólidos en segmento lingular superior, de 4 mm (imagen 158) y en segmento superior del lóbulo inferior derecho de 2 mm (imagen 166). Opacidades lineales y en vidrio esmerilado en ambos recesos costofrénicos posteriores. No se observa derrame pleural ni neumotórax. No se observa linfonodos mediastínicos mayores de 10 mm. Corazón de tamaño normal. Calcificaciones en válvula aórtica. Sin derrame pleural. Grandes vasos mediastínicos de calibre y trayecto normales. Placas parietales calcificadas en aorta, tronco braquiocefálico y coronarias. No se observan lesiones infiltrativas en esqueleto torácico. Cambios degenerativos de columna vertebral.

Impresión:
Nódulos pulmonares de naturaleza indeterminada. Ateromatosis aórtica y coronaria.